Informe de TC de tórax

Descripción de hallazgos:
Árbol tráqueo-bronquial principal permeable. Grandes vasos mediastínicos de trayecto y calibre normal. Pulmones bien insuflados, sin imágenes de condensación. En el lóbulo medio se identifican un nódulo subpleural que mide 3 mm de diámetro mayor y otro de morfología triangular, de 2 mm. No se identifican signos de fibrosis ni engrosamiento del intersticio. No se observa derrame pleural. No se observa linfonodos mediastínicos aumentados de tamaño. Disminución de tamaño de adenopatías axilares, las cuales ahora son de tamaño normal, miden 10 mm (previamente 17). Corazón de tamaño normal. No se observa derrame pericárdico. Tiroides de estructura heterogénea.

Impresión:
Pequeños nódulos sin cambios al comparar con examen anterior. Disminución de tamaño de adenopatías axilares, en comparación con examen previo.